TC DE TÓRAX

HALLAZGOS:
Examen técnicamente adecuado, con buena opacificación de la arteria pulmonar y sus ramas. No se observan defectos de llene en el árbol arterial pulmonar compatibles con trombos. Tronco de la arteria pulmonar de 23 mm de diámetro. Cámaras cardiacas de tamaño conservado, con relación VD/VI < 1. Grandes vasos mediastínicos de trayecto y calibre normales. No se observan linfonodos mediastínicos aumentados de tamaño. Superficies pleurales y pericardio sin alteraciones. Árbol traqueo-bronquial principal permeable. No se observan nódulos sospechosos. Ha aumentado la extensión y densidad del compromiso pulmonar bilateral especialmente en los lóbulos inferiores donde han aparecido otras opacidades de condensación, asociado a disminución de volumen. Esqueleto torácico sin lesiones traumáticas ni infiltrativas evidentes. En porciones visibles del abdomen se observa esteatosis hepática y lesiones hipodensas hepáticas de aspecto quístico.

IMPRESIÓN:
Examen sin evidencias de tromboembolismo pulmonar. Aumento del compromiso pulmonar multifocal por COVID-19.